Tomografía computada de tórax
Descripción de hallazgos: Árbol traqueo-bronquial principal permeable. No se observan focos de condensación ni nódulos sospechosos. Atelectasias subsegmentaria bibasales. Superficies pleurales y pericárdica sin alteraciones. Corazón de tamaño normal. Grandes vasos mediastínicos de calibre normal. Linfonodos paratraqueales derechos de hasta 8 mm con calcificación central y otra hiliar derecha de 8 mm calcificada, no se observan adenopatías mediastínicas ni hiliares. En el esqueleto torácico no se observan lesiones traumáticas ni destructivas. Cambios degenerativos dorsolumbares.
Impresión diagnóstica: Sin hallazgos de significado patológico específico